Descripción de hallazgos: Árbol traqueo-bronquial principal permeable. Aumento de tamaño y confluencia de las masas de partes blandas que rodean los bronquios para los segmentos superior y basal posterior del LID. Actualmente el componente para el segmento basal posterior presenta un diámetro axial máximo de 46 mm, contactando la arteria segmentaria sin determinar amputación. También se observa aumento del número y tamaño de los nódulos pulmonares bilaterales, a modo ejemplo, dos nódulos en segmento posterior del lóbulo superior derecho de 14 mm que antes median hasta 9mm, uno de ellos con broncograma aéreo (imágenes 186 y 194), dos nódulos en segmento anteromedial del lóbulo inferior izquierdo de 15 mm que antes medían hasta 8 mm (imágenes 224,y 260), nódulos subpleurales en segmento basal posterior del lóbulo inferior derecho de 20 mm (imágenes 343 y 353) que antes median 10 mm y un nódulo en el segmento basal posterior del lóbulo inferior izquierdo de 16 mm antes de 9mm (imagen 248) No se observa imágenes de condensación. No se identifica derrame pleural. Corazón de tamaño normal. Pericardio sin alteraciones. Grandes vasos mediastínicos de trayecto y calibre conservados. Placas ateromatosas aorticas y en vasos coronarios. Linfonodos hiliares derechos de hasta 13 mm. No se observan linfonodos mediastínicos mayores de 10mm. Aumento de tamaño de los linfonodos paracardíacos derechos, que miden hasta 10 mm. Se ha hecho evidente una adenopatía en la cadena mamaria interna derecha de 8 mm. Esqueleto torácico sin lesiones traumáticas ni infiltrativas evidentes. Catéter venoso central derecho con extremo distal en vena cava superior.
Impresión: Significativo aumento de tamaño de los nódulos y masas pulmonares bilaterales. Han aparecido adenopatías hiliares derechas, en cadena mamaria interna derecha y han aumentado de tamaño las adenopatías paracardíacas. Ateromatosis aortocoronaria. NO VALIDAR